Tomografía computada de tórax

Descripción de hallazgos:
Árbol traqueo-bronquial principal permeable. Disminución de volumen del campo pulmonar izquierdo por lobectomía inferior izquierda, con clips quirúrgicos en hilio. Opacidades reticulares de aspecto cicatricial en língula, sin cambios. Nódulos sólidos paracisural derecho de 4 mm (Imagen 127) y en el segmento apicosposterior del LSI de 6 mm (imagen 123), no muestran variaciones significativas. Nódulos en vidrio esmerilado de 6 mm en segmento ápico-posterior del LSI (imagen 92) y basal lateral del LID (imagen 214) y otro de 4 mm en lóbulo superior izquierdo (Imagen 138) tampoco muestran variaciones. Nódulo calcificado de 4 mm en el segmento apical del LSD, benigno, sin cambios. No han aparecido nuevos nódulos sospechosos, ni imágenes de condensación. Superficies pleurales y pericardio sin alteraciones. Corazón de tamaño normal. Grandes vasos mediastínicos de calibre y trayecto conservados. No se observan linfonodos mediastínicos aumentados de tamaño. Esqueleto torácico sin lesiones traumáticas ni infiltrativas evidentes. Nódulos hipodensos bilaterales en la glándula tiroides, que impresionan de leve mayor tamaño.

Impresión:
Control de cáncer pulmonar tratado, con estabilidad de los nódulos pulmonares respecto exámenes previos (el más antiguo de enero de 2015). Nódulos tiroídeos bilaterales.